Hallazgos:
Traqueostomía con extremo distal a 46 mm de la carina, con trayecto transtiroideo. Llama la atención, respecto de examen previo, la aparición de un tejido con densidad de las partes blandas que compromete de la región cervical dentro de la laringe hasta nivel del arco aórtico, rodeando la vía aérea y hacia posterior del esófago. Existe pérdida definición de la pared lateral derecha de la vía aérea por sobre y hasta nivel de la traqueostomía, con presencia de líquido laminar y burbujas de gas en el lóbulo tiroideo derecho. No se identifica un plano de clivaje entre en esófago superior y la pared posterior de la tráquea. El tejido partes blandas no impresiona comprometer los grandes vasos cervicales, sin embargo, ramas arteriales tiroideas se encuentran en el espesor de este tejido. Árbol traqueo-bronquial principal permeable. Secreciones en la tráquea y bronquio fuente derecho. Pequeño foco de condensación en el segmento posterior del lóbulo superior derecho y tenues densidades centrolobulillares pulmonares derechas y en el lóbulo inferior izquierdo, mayores en el lóbulo inferior derecho. Atelectasias subsegmentarias bibasales. No se observa nódulos sospechosos. Superficies pleurales y pericardio sin alteraciones. Corazón de tamaño normal. Grandes vasos mediastínicos de trayecto y calibre normales. No se observa linfonodos mediastínicos aumentados de tamaño. Esqueleto torácico sin lesiones traumáticas ni infiltrativas evidentes. Catéter yugular derecho con extremo distal en vena cava superior. Aumento de volumen y densidad de las partes blandas de la región axilar derecha y de la pared torácica derecha.

Impresión:
Tejido de partes blandas cervical, con las características descritas, compatible con compromiso por enfermedad de base, asociado a extensos cambios inflamatorios cervicales, solución de continuidad en la pared lateral derecha de la tráquea supratraqueostomía y signos de indirectos de fístula traqueoesofágica. Pequeño foco de condensación del lóbulo superior derecho y opacidades centrolobulillares bilaterales que impresionan de origen inflamatorio-infeccioso. Compromiso de partes blandas axilar y pared torácica derecha, también posiblemente por enfermedad de base.